TC de tórax
Hallazgos: Aorta torácica de calibre y trayecto conservados en todos sus segmentos. Arteria subclavia izquierda de calibre y trayecto habituales. No se observan placas ateromatosas. Arterias axilares y humerales permeables, estudiadas hasta el codo. Venas subclavias y yugulares de calibre normal. No se demostró evidencia de compresión arterial o venosa de los vasos subclavios. Tronco de la arteria pulmonar de 25 mm de diámetro. Restantes grandes vasos reactivo de calibre y trayecto normales. Corazón de tamaño normal. Linfonodos mediastínicos de tamaño normal. Superficies pleurales y pericardio sin alteraciones. Árbol traqueo-bronquial principal permeable. Pulmones adecuadamente insuflados, sin imágenes de condensación ni nódulos sospechosos. Esqueleto torácico sin lesiones. No se observan costillas cervicales.
Impresión: Examen sin hallazgos patológicos.